TC de tórax

Hallazgos:
Examen evaluado en espiración y con artefacto de movimiento. Árbol tráqueo-bronquial principal de calibre normal y permeable. Pulmones hipoinsuflados, con áreas en vidrio esmerilado posteriores bibasales de aspecto hipoventilatorio y focos de condensación basales izquierdos. Nódulo calcificado de 4 mm, paracisural, en el segmento basal anterior del LID, benigno. Nódulo sólido de 6 mm en el segmento basal lateral del LID de naturaleza indeterminada. No hay derrame pleural ni neumotórax. Aorta toráxica, troncos arteriales supra aorticos y arteria pulmonar de calibre normales y permeables. Corazón de tamaño normal, sin derrame pericardico. No se observa linfonodos mediastínicos mayores a 10 mm. Adenopatia hiliar izquierda. Suturas de estereotomía sin evidencias de fracturas. Calcificaciones parietales de arota torácica.

Impresión diagnóstica:
Focos de condensación basales posteriores izquierdos. Pequeño nódulo pulmonar basal lateral del LID de naturaleza indeterminada. Ateromatosis calcica aórtica.